Hallazgos: Tronco de la arteria pulmonar de calibre normal. Se observa defectos de llene de morfología lineal, parcialmente oclusivos en la rama anterior del lóbulo superior izquierdo una membrana incompleta en la rama inter lobar derecha, y algunos pequeños defectos en ramas segmentarias de lóbulos inferiores, no observo imágenes de embolia aguda. Ventrículo derecho de calibre normal, sin evidencias de dilatación o hipertrofia. Aorta torácica de calibre conservado, sin evidencias de hematoma, arterias bronquiales levemente prominentes. Tráquea y bronquios principales permeables, opacidades lineales de aspecto cicatricial en los lóbulos inferiores y algunas opacidades aisladas en vidrio esmerilado y en los lóbulos superiores. Nódulo en vidrio esmerilado puro, de 6 mm en lóbulo superior derecho. Esta lesión ya estaba presenta en estudio previo de año 2012, si bien en dicho estudio media 4 mm.
Impresión: Defectos lineales de llene en ramas distales del árbol pulmonar, compatibles con secuelas de tromboembolismo previo, sin imágenes categóricas de tromboembolismo reciente. Prominencia de arterias bronquiales en este mismo contexto. Cicatrices parenquimatosas en lóbulos inferiores. Nódulo en vidrio esmerilado persistente desde año 2012, con leve crecimiento, sospechoso de lesión neoplásica de bajo grado.